Informe de TC de tórax
Descripción de hallazgos: Vía aérea principal permeable, de paredes engrosadas. Secreciones en el lumen de la tráquea y bronquios fuentes. Extenso enfisema pulmonar centroacinar y paraseptal. Atelectasia completa del lóbulo medio, de aspecto crónico, con bronquio principal permeable. Foco de condensación mal delimitado en la periferia del lóbulo inferior derecho. Destaca una imagen quística de pared engrosada de forma asimétrica, ubicada en el segmento basal posterior del lóbulo inferior izquierdo de aproximadamente 14 mm en el eje axial (imagen 160). Derrame pleural laminar derecho. Grandes vasos mediastínicos de calibre normal. Calcificaciones parietales aórticas. Corazón de tamaño conservado, sin derrame pericárdico. Calcificaciones en arterias coronarias. Linfonodos retrotraqueal, paratraqueales superiores e inferiores derechos, prevasculares, subcarinales, paraaórticos izquierdos e hiliares derechos aumentados de tamaño hasta 14 mm. No se observa lesiones óseas destructivas. Pequeñas imágenes hipodensas renales izquierdas, de aspecto quístico.
Impresión: Foco condensación del lóbulo inferior derecho, compatible con neumonía. Extenso enfisema pulmonar. Atelectasia crónica del lóbulo medio. Quiste de pared engrosada en el lóbulo inferior izquierdo, que puede corresponder a lesión inflamatoria o neoplásica. Se sugiere controlar. Adenopatías mediastínicas e hiliares derechas. Ateromatosis aortocoronaria.